TOMOGRAFÍA COMPUTADA DE TÓRAX
DESCRIPCIÓN DE HALLAZGOS: Arbol tráqueo bronquial principal permeables. No hay foco de condensación ni derrame pleural. Cuatro pequeños nódulos calcificados bilaterales, el mayor de 4.4 mm. paracisural izquierdo. Grandes vasos mediastínicos son de trayecto conservado. Aorta ascendente mide 33 mm., descendente 21 y tronco de la arteria pulmonar levemente dilatada midiendo hasta 28 mm. Linfonodos mediastínicos menores de 10 mm. Equeleto óseo sin alteraciones
IMPRESIÓN DIAGNÓSTICA: Examen sin evidencias de diseminación intratorácica.